TC de tórax

Hallazgos:
Árbol traqueobronquial principal es permeable. Pulmones adecuadamente insuflados, opacidades nodulares agrupadas centrolobulillares con patrón en árbol en brote en el lóbulo superior derecho, no evidentes en estudio previo. Superficies pleurales y pericardio sin alteraciones. Corazón de tamaño normal. Grandes vasos mediastínicos de trayecto y calibre normal. Linfonodos mediastínicos paratraqueales inferiores izquierdos de 8 mm. Adenopatías hiliares derechas de hasta 11 mm, no visibles en estudio previo. Esqueleto torácico sin lesiones traumáticas ni destructivas.

Impresión:
Opacidades centrolobulillares en el lóbulo superior derecho, y adenopatías en ese hilio pulmonar, que no eran evidentes en estudio previo, pueden corresponder a un cuadro inflamatorio - Infeccioso, se sugiere controlar.